Hallazgos: Examen técnicamente adecuado, con buena opacificación de la arteria pulmonar y sus ramas. No se observan defectos de llene en el árbol arterial pulmonar compatibles con trombos. Tronco de la arteria pulmonar de 28 mm de diámetro. Cámaras cardiacas de tamaño conservado, con relación VD/VI < 1. Engrosamiento de las paredes el VI. Leve derrame pericárdico. Algunas placas calcificadas en vasos coronarios. Dilatación de la vena cava inferior. No se observan linfonodos mediastínicos aumentados de tamaño. Árbol traqueo-bronquial principal permeable. Disminución de las múltiples opacidades en vidrio esmerilado y de relleno alveolar de predominio peribroncovascular, ubicadas en todos los lóbulos y del engrosamiento intersticio axial y septal liso difuso. Pequeños focos nuevos de vidrio esmerilado en el ápice derecho y la periferia del lóbulo inferior izquierdo, inespecíficos. Derrame pleural laminar bilateral. Esqueleto torácico sin lesiones.
Impresión: Examen sin evidencias de tromboembolismo pulmonar. Disminución de los signos de edema pulmonar. Hipertrofia ventricular izquierda. Ateromatosis coronaria.